Tomografía computada de tórax
Hallazgos: Aorta torácica de calibre y trayecto conservados en sus segmentos torácicos. Segmento Medida (mm) Anillo valvular aórtico 24 x 28 Porción sinusal 32 x 31 x 35 Unión sino-tubular 31 x 30 Aorta ascendente proximal 32 x 31 Aorta ascendente distal 26 x 28 Arco aórtico transverso 24 x 27 Arco aórtico distal 28 x 25 Istmo 26 x 27 Aorta descendente 26 x 25 No se observa flap de disección ni hematoma intramural. Numerosas placas ateromatosas parcialmente calcificadas en aorta ascendente, arco, porción descendente y vasos supraaórticos, destacando una pequeña placa hipodensa de aspecto vulnerable en el origen de la arteria subclavia izquierda. Placas de ateroma calcificadas en arterias coronarias. Bypass coronarios de aorta ascendente a coronaria derecha y de aorta ascendente a circunfleja, permeables. Tronco de la arteria pulmonar de 23 mm de diámetro. Corazón aumentado de tamaño, por crecimiento de VI, su tercio apical presenta adelgazamiento parietal y una imagen lineal hipodensa subendocárdica. Linfonodos mediastínicos de tamaño normal. Superficies pleurales y pericardio sin alteraciones. Árbol traqueo-bronquial principal permeable. Pulmones adecuadamente insuflados, sin imágenes de condensación. Nódulo pulmonar calcificado en lóbulo inferior izquierdo, de 6 mm, benigno. No se observa nódulos sospechosos. Opacidades lineales con calcificaciones en la región apical del pulmón izquierdo de aspecto secuelar. Esqueleto torácico sin lesiones de aspecto agresivo. Suturas de esternotomía en línea media, continuas.
Impresión: Ateromatosis aórtica, de vasos supraaórticos y de arterias coronarias, con cambios de cirugía de revascularización miocárdica y pequeña placa de aspecto vulnerable en el origen de la arteria subclavia izquierda. Dilatación y cambios de aspecto secuelar isquémico del VI.